Informe de TC de tórax
Hallazgos: La masa del lóbulo inferior derecho permanece sin cambios de morfología ni tamaño, mide 38 x 20 mm. Ha aparecido un nódulo lobulado de 10 mm. de diámetro en el segmento superior del lóbulo inferior derecho. Superficies pleurales normales. Aorta de calibre normal. El tronco de la arteria pulmonar principal mide 31 mm. Corazón de tamaño normal. Líquido pericárdico laminar. Linfonodos mediastínicos normales. Catéter de quimioterapia con extremo en vena cava superior. Lesiones óseas blásticas costales, esternales y de cuerpos vertebrales sin variaciones.
Impresión: Aparición de un nódulo pulmonar de 10 mm en el segmento superior del lóbulo inferior derecho. Masa pulmonar derecha sin variación. Lesiones blásticas vertebrales, costales y esternales. Aumento de calibre de la arteria pulmonar.